TC de tórax

Hallazgos:
Árbol traqueo-bronquial principal permeable. Ha aparecido un nódulo sólido de forma irregular, parcialmente delimitado, de 8 mm, ubicado en el segmento ápico-posterior del LS izquierdo (imagen 69). Superficies pleurales y pericardio sin alteraciones. Corazón de tamaño normal. Grandes vasos mediastínicos de calibre conservado. No se observan adenopatías mediastínicas, hiliares ni axilares. Esqueleto torácico sin lesiones de aspecto agresivo.

Impresión:
Nódulo pulmonar izquierdo que plantea diagnóstico diferencial entre una lesión de origen inflamatorio versus implante secundario, se sugiere controlar con tomografía en 6 a 8 semanas.